HALLAZGOS:
Persiste trayecto fistuloso inmediatamente supraesternal, desde dehiscencia de anastomosis proximal hacia el plano dermo-epidérmico. En este estudio se evidencia colección hidroaérea, de paredes mal definidas, que contacta trayecto fistulosos y se extiende por la pared torácica anterior comprometiendo el músculo pectoral mayor y los planos cutáneo y subcutáneo hacia lateral, el músculo esternocleidomastoideo hacia cefálico, con extensión hacia el mediastino superior , Contacta el trayecto del catéter de quimioterapia subclavio izquierdo. Compromiso litico en la cortical posterior del extremo proximal de la clavicula, en relacion con la colección antes descrita. Persiste derrame pleural izquierdo, de similar cuantía, con resolución del derrame pleural derecho. Parénquima pulmonar con signos de enfisema paraseptal y centroacinar. Condensación atelectásica en relación a derrame pleural izquierdo. Cámaras cardiacas de tamaño normal. Arbol traqueo bronquial principal permeable.

IMPRESIÓN:
Colección hidroaérea mal definida de la pared torácica anterior, con compromiso de los planos musculares, cutáneos y extensión a mediastino superior, con foco de osteomielitis de la porción medial de la clavícula